INFORME DE TC DE TÓRAX

HALLAZGOS:
Árbol traqueo-bronquial principal permeable. Persisten bronquiectasias cilíndricas en el segmento basal posterior del LID, sin cambios. No se observan imágenes de condensación ni nódulos sospechosos. Persisten opacidades lineales de aspecto residual en segmento posterior del lóbulo superior derecho, y basal posterior del lóbulo inferior izquierdo. Han disminuido levemente las opacidades en vidrio esmerilado del segmento basal posterior del lóbulo inferior derecho. Superficies pleurales y pericardio sin alteraciones. Disminución del calibre de la vena yugular interna izquierda e interrupción del tronco braquiocefálico izquierdo, compatible con trombosis antigua permeabilizada por colaterales; sin cambios. Colaterales venosa mediastínicas incluyendo varices esofágicas de tercio superior. Aorta y arteria pulmonar de calibre y trayecto normales. Ateromatosis cálcica aórtica. Corazón de tamaño normal. Grandes vasos mediastínicos de trayecto y calibre normales. No se observan linfonodos mediastínicos aumentados de tamaño. Esqueleto torácico sin lesiones traumáticas ni infiltrativas. Hernia hiatal por deslizamiento de la anastomosis esófago yeyunal, sin cambios.

IMPRESIÓN:
Examen sin evidencias de diseminación actual. Ateromatosis cálcica aórtica. Hernia hiatal por deslizamiento.